TC de tórax

Hallazgos:
Vía aérea central principal permeable. No se identifican focos de condensación. Bandas atelectásicas en lóbulo medio. Pequeños nódulos pulmonares derechos subpleurales de 3 y 6 mm en lóbulo superior derecho (imágenes 39 y 77), nódulo sólido de 2 mm apical derecho (imagen 62) y otro de 4 mm en segmento superior del lóbulo inferior derecho. Dos opacidades nodulares en vidrio esmerilado adyacentes a la cisura menor de 4 mm (imágenes 150 y 147). Nódulos calcificados izquierdos, benignos. Corazón de tamaño normal. Superficies pleurales y pericardio sin alteraciones. Grandes vasos del mediastino de calibre y trayecto conservado. No se observa linfonodos mediastínicos mayores de 10 mm. Esqueleto torácico sin lesiones agresivas.

Impresión:
Pequeños nódulos sólidos y subsólidos derechos, indeterminados.